INFORME DE TC DE TÓRAX
HALLAZGOS: Se obtuvo una representación adecuada del tronco y las ramas de la arteria pulmonar, el tronco de la arteria pulmonar mide 2.4 cm. Defectos de llene en el origen de las ramas lobar superior e inferior del pulmón derecho, que se extienden a las ramas segmentarias. También hay defectos de llene más pequeños en ramas subsegmentarias del lóbulo superior izquierdo. La relación de diámetro del ventrículo derecho en relación al ventrículo izquierdo es menor a 1. En la orejuela de la aurícula derecha se advierte un defecto de llene de aproximadamente 2 cm. que parece corresponder a un trombo, lo que se podría corroborar con eco-cardiografía. Derrame pericárdico de carácter leve. Discreta cantidad de líquido retro-esternal. Sutura de alambre esternal con asas continuas, no observo resalte de la esternotomía. La aorta torácica de calibre, sin alteraciones parietales.
IMPRESIÓN: Tromboembolismo pulmonar bilateral mayor a derecha. Derrame pleural bilateral de moderada cuantía. Atelectasia de ambos lóbulos inferiores. Imagen muy sugerente de un trombo de la orejuela derecha.